Tomografía computada de tórax
Hallazgos: Tráquea y bronquios principales de calibre normal, permeables. Se ha agregado nódulo de 4 mm en segmento superior del lóbulo inferior derecho, no visible en estudio previo. Nódulos parcialmente calcificados de 2 mm segmento basal lateral del lóbulo inferior izquierdo y anterior del lóbulo superior ipsilateral, no visibles en estudio. No se han agregado otras lesiones nodulares pulmonares ni áreas de condensación. Persiste de foco de vidrio esmerilado en segmento apicoposterior de lóbulo superior izquierdo, probablemente determinado por fenómenos postratamiento. No ha variado respecto del control previo. Leve reticulado subpleural en el lóbulo superior izquierdo post actínico. No hay evidencias de derrame pleural. Corazón de tamaño normal. Arteria pulmonar de calibre conservados. Aorta de calibre y trayecto normales, con placas de ateroma calcificada las paredes. Vena cava superior y tronco vasculares supraaórticos de calibre normales. No se han agregado adenopatías mediastínicas ni axilares. Glándula tiroides y esófago sin cambios. Pared torácica sin lesiones. Extensos cambios postquirúrgicos de mastectomía izquierda y axilares ipsilaterales. Múltiples lesiones óseas de carácter blástico en esternón y cuerpo vertebral de T9 que evidencian mayor tamaño. Se han agregado múltiples lesiones blásticas en cuerpos vertebrales y arcos posteriores de T1, T3, T4, T5, T6, T7, T8, T11 t T12. Se han agregado nuevas lesiones óseas blásticas en sexto y séptimo arco costal derecho.
Impresión: Control Ca de mama izquierdo operado. Progresión del compromiso óseo secundario, con extenso compromiso de columna dorsal, esternón y algunos arcos costales. Pequeño nódulo pulmonar derecho no estaba presente en estudio anterior.